TC de tórax
Descripción de hallazgos: Árbol traqueobronquial principal permeable. Bronquios de calibre conservado. Resolución significativa de las opacidades pulmonares bilaterales, persistiendo algunas finas bandas parenquimatosas subpleurales y opacidades en vidrio esmerilado parcheado bilateral, de menor densidad y predominio periférico. Ya no se aprecian focos de condensación en este control. Se ha resuelto el derrame pleural bilateral Corazón de tamaño normal. Pericardio sin alteraciones. Grandes vasos mediastínicos de calibre normal. Ateromatosis cálcica aórtica, de coronarias y troncos supraaórticos. Linfonodos mediastínicos de tamaño normal. Esqueleto torácico sin lesiones de aspecto agresivo. Cambios degenerativos en columna dorsal y articulación glenohumeral izquierda izquierda.
Impresión diagnóstica: Control de neumonía por COVID-19 con disminución significativa del compromiso pulmonar, hallazgos que han sido descritos en etapa de resolución. Se han resuelto los focos de condensación y el derrame pleural bilateral. Ateromatosis aortocoronaria y de vasos supraórticos.